TOMOGRAFÍA COMPUTADA DE TÓRAX

DESCRIPCIÓN DE HALLAZGOS:
Árbol traqueo-bronquial principal permeable. Algunas impactaciones mucosas en los bronquios distales de los lóbulos inferiores. No se observa imágenes de condensación. Nódulos centrolobulillares bilaterales, algunos con distribución en “árbol en brote” y engrosamiento de paredes bronquiales, de predominio en los segmentos posterior de LSD, LM, língula y en ambas bases, asociados a pequeños focos parcheados de vidrio esmerilado y relleno alveolar en los lóbulos inferiores. No se observa nódulos sospechosos. Superficie pleural y pericardio sin alteraciones. Corazón de tamaño normal. Stent en arteria coronaria DA. Grandes vasos mediastinicos de calibre y trayecto normales. Ateromatosis cálcica de la aorta y de vasos supraaorticos. No se observa linfonosos mediastinicos ni axilares aumentados de tamaño. Secuela de fractura de segundo arco costal anterior izquierdo. Resto esqueleto torácico sin lesiones óseas traumáticas ni destructivas. Hernia hiatal por deslizamiento. Atrofia renal bilateral.

IMPRESIÓN:
Signos de bronquiolitis infecciosa bilateral. Ateromatosis cálcica aortica. Hernia hiatal.